TC DE TÓRAX
HALLAZGOS: Examen limitado por acentuado artefacto de movimiento respiratorio, especialmente en las bases. No se observa focos de condensación ni nódulos pulmonares de carácter sospechoso. Leve derrame pleural bilateral mayor a izquierda. No se observa neumotórax. Grandes vasos mediastínicos permeables y de calibre normal. Corazón de tamaño normal, no se observa derrame pericárdico. Catéter central derecho con extremo en vena braquiocefálica izquierda. Sonda enteral avanzada a estómago. No se observan adenopatías. Fracturas costales anteriores izquierdas, casi a la altura de la unión costocondral, en de los arcos sexto, séptimo, octavo y noveno, sin desplazamiento significativo, levemente anguladas, con signos de consolidación en evolución